TC de tórax

Hallazgos:
Árbol tráqueo-bronquial principal permeable. Imagen de partes blandas parahiliar inferior derecha de similar característica que en examen previo, envuelve e infiltra las paredes de los bronquios intermedios y segmentarios del lóbulo medio provocando estenosis y atelectasia parcial del segmento lateral de similar amplitud en comparación a examen previo. No se observan las opacidades en vidrio esmerilado descrita en el examen anterior. No se observa derrame pleural. Superficies pleurales y pericardio sin alteraciones. Corazón de tamaño normal. Grandes vasos mediastínicos de calibre y trayecto conservado. Catéter venoso subclavio izquierdo con extremo distal en la vena cava superior y reservorio en el tejido subcutáneo anterior al músculo pectoral mayor izquierdo. Han disminuido de tamaño adenopatías paratraqueales derechas p.ej. una paratraqueal de 11 mm mide 6 mm. El resto de las adenopatías descritas no presentan variaciones. Persisten lesiones óseas, la más evidente en el cuerpo esternal, sin variaciones. Dilatación del esófago torácico y cambios post quirúrgicos del esófago inferior. Cambios degenerativos discales dorsales inferiores.

Impresión diagnóstica:
Diminución de tamaño de adenopatías paratraqueales. Lesión neoplásica parahiliar derecha similar a examen previo. Metástasis óseas sin cambios.